TC de tórax
Hallazgos: Tráquea y bronquios principales permeables. Enfisema centrolobulillar y paraseptal. No se observan focos de condensación ni signos de enfermedad intersticial. Adyacente a la cisura menor se observa un pequeño nódulo de 3 mm de diámetro. Grandes vasos y corazón de tamaño y configuración normal. No se observan linfonodos hiliares o mediastínicos aumentados de tamaño. Ascenso de la cupula diafragmatica derecha secundario a colección subfrénica.